Informe de TC de tórax
Hallazgos: Vía aérea central principal permeable. Pulmones poco insuflados, sin focos de condensación ni nódulos pulmonares mayores de 6 mm. Engrosamiento liso septal bilateral de predominio en bases pulmonares. Bandas atelectásicas en el lóbulo medio y ambos lóbulos inferiores. Dilatación del tronco de la arteria pulmonar, que alcanza los 36 mm. Aorta torácica de calibre normal, con leve calcificación en el arco Corazón aumentado tamaño en forma global, con mayor dilatación de la aurícula derecha. Cambios postquirúrgicos de revascularización miocárdica. Calcificaciones en vasos coronarios. Pericardio fino, sin derrame. No se aprecia derrame pleural significativo. Adenopatías paratraqueales inferiores bilaterales de hasta 12 mm. Linfonodos subcarinales calcificados. Esqueleto torácico sin lesiones agresivas evidentes.
Impresión: Signos de edema pulmonar. Dilatación del tronco de la arteria pulmonar. Cardiomegalia. Ateromatosis aortocoronaria. Adenopatías mediastínicas.